Informe de TC de tórax
Descripción de hallazgos: Tráquea permeable. Atelectasia casi completa, de aspecto cicatricial del lóbulo superior izquierdo, con bronquiectasias en su interior. No se observan lesiones endobronquiales, masas ni imágenes nodulares sospechosas a este nivel. Enfisema de predominio centrolobulillar mayor en la regiones superiores. Nódulo de 3 mm en segmento lateral del lóbulo medio. Atelectasias subsegmentarias en lóbulos medio y basal izquierdo. Leve derrame pleural izquierdo de densidad líquida. Pericardio fino. Corazón de tamaño normal. Grandes vasos mediastínicos de calibre y trayecto normales. Calcificaciones aórticas, supraaórticas y de las arterias coronarias. No se observan linfonodos mediastínicos aumentados de tamaño. Pequeña hernia hiatal. Nódulo tiroideo izquierdo de 8 mm. Lesiones osteolíticas de aspecto agresivo en los cuerpos vertebrales de T6 y T10, escápula derecha, segunda y octava costilla izquierda, .
Impresión: Metástasis óseas. Atelectasia cicatricial en el lóbulo superior izquierdo. Bronquiectasias. Pequeño nódulo pulmonar derecho de aspecto inespecífico. Leve derrame pleural izquierdo. Enfisema pulmonar. Ateromatosis aórtica y coronaria. Hernia hiatal.